TC de tórax
Hallazgos: Tráquea y bronquios principales permeables y de calibre normal. Leve neumotórax derecho un 2% aproximadamente. No se observan focos de condensación ni derrame pleural. Grandes vasos de configuración y calibre conservado. Corazón de tamaño normal. No se observan colecciones ni evidencias de sangramiento mediastínico. Fractura no desplazada de primera costilla derecha asociado a leve aumento de partes blandas, más probablemente a hematoma perilesional.
Impresión: Fractura costal derecha. Leve neumotórax derecho.